Informe de TC de tórax
Hallazgos: Árbol traqueo-bronquial principal permeable. No se observan focos de condensación ni nódulos sospechosos. No se observa engrosamiento ni derrame pleural. Tampoco hay neumotórax. Corazón de tamaño normal. No se identifica engrosamiento ni derrame pericárdico. Grandes vasos mediastínicos de trayecto y calibre conservados. No se visualizan adenopatías hiliares ni mediastínicas. No se observa lesiones óseas traumáticas ni destructivas en el esqueleto torácico.
Impresión diagnóstica: Examen sin evidencia de metástasis de primario conocido.